TC DE TÓRAX

HALLAZGOS:
Vía aérea principal permeable. Múltiples focos parcheados en vidrio esmerilado de distribución predominantemente periférica, con engrosamiento septal liso constituyendo patrón “en empedrado”, mejor representado en LSD y língula. Se asocian a focos de condensación, algunos con signo de halo inverso, que comprometen preferentemente los segmentos más posteriores de ambos campos pulmonares. Bandas parenquimatosas subpleurales en ambos lóbulos inferiores. Quiste aéreo de 25 mm en el segmento basal posterior del lóbulo inferior derecho. No se identifica derrame pleural. Grandes vasos mediastínicos de trayecto y calibre normal. Corazón de tamaño normal, no se observa derrame pericárdico. Adenopatía paratraqueal inferior derecha de 10 mm, de aspecto reactivo. No se observa lesiones óseas de aspecto agresivo.

IMPRESIÓN:
Hallazgos altamente sugerentes de neumonía por COVID-19, con algunos signos de organización.